Hallazgos: Vía aérea principal permeable. Bronquio traqueal para el lóbulo superior derecho. Pequeños nódulos parietales en la tráquea superior, posiblemente secreciones. No se observa focos de condensación ni nódulos pulmonares de carácter sospechoso. Banda atelectásica lingular. Superficie pleural lisa, no se observa derrame. Grandes vasos mediastínicos permeables y de calibre normal. Corazón de tamaño normal, no se observa derrame pericárdico. Linfonodos mediastínicos normales. Sin lesiones óseas de carácter agresivo.
Impresión diagnóstica: Sin evidencia de diseminación secundaria..